TOMOGRAFÍA COMPUTADA DE TÓRAX

HALLAZGOS:
Árbol traqueo-bronquial principal permeable, con secreciones bronquiales. Nódulos paracisurales izquierdos de 3 (imagen 114) y 6 mm (imagen 111) No se observan imágenes de condensación. Atelectasia parcial del lóbulo inferior izquierdo y de la língula, bandas atelectásicas basales derechas. Mínimo derrame pleural izquierdo. Corazón de tamaño aumentado. Pericardio sin alteraciones. Tronco de la arteria pulmonar de diámetro aumentado, mide 32 mm. Dilatación del arco de la vena ácigos. Aorta de calibre conservado con múltiples placas ateromatosas calcificadas en la aorta ascendente, arco aórtico y aorta descendente. Adenopatía retrocrural derecha de 6 mm. No se observan otros linfonodos mediastínicos aumentados de tamaño. Aumento de tamaño del lóbulo tiroideo derecho. Múltiples lesiones de aspecto lítico en el esternón, cuerpos vertebrales dorsales y arcos costales, con fracturas en el 3°, 4°, 10° y 11° arcos costales izquierdos y 9° arco costal derecho.

IMPRESIÓN DIAGNÓSTICA:
Mínimo derrame pleural izquierdo. Atelectasias parciales del lóbulo inferior derecho y língula. Dilatación del tronco de la arteria pulmonar. Cardiomegalia. Múltiples lesiones líticas de aspecto metastásico en el esqueleto torácico. Adenopatía retrocrural derecha. Bocio. Fracturas costales.